TC de tórax
Descripción de hallazgos: Árbol traqueo bronquial principal permeable. No se observa imágenes de condensación. Persisten nódulos de bordes poligonales subpleurales de hasta 8 mm, sin cambios. No han aparecido nuevos nódulos. Superficies pleurales y pericardio sin alteraciones. Corazón de tamaño normal. Calcificaciones en arterias coronarias. Grandes vasos mediastínicos de trayecto y calibre normales. No se observan linfonodos mediastínicos aumentados de tamaño. Esqueleto torácico sin lesiones infiltrativas. Foco esclerótico en el segundo arco costal anterior izquierdo, compatible con foco de enostosis. Pequeña hernia hiatal por deslizamiento y cambios quirúrgicos esófago - gástricos.
Impresión: Examen sin cambios respecto a estudios previos.